DESCRIPCIÓN DE HALLAZGOS:
Aorta torácica permeable y de calibre normal, no se observa hematomas parietales ni flap de disección, tampoco cambios inflamatorios perivasculares. Placas de ateroma parcialmente calcificadas en la pared de la aorta y troncos supraaórticos, algunas de superficie ulcerada en la aorta descendente. Tronco arterial pulmonar permeable y de calibre normal, sin trombos en sus ramas principales. Arterias bronquiales derechas prominentes, miden hasta 2 mm. Corazón de tamaño normal, extensas calcificaciones en arterias coronarias. No se observa derrame pericárdico. Tampoco adenopatías ni derrame pleural. Muy pequeña hernia hiatal por deslizamiento. Vía aérea principal permeable. Bronquiolectasias cilíndricas en el segmento posterior del lóbulo superior derecho, el que se encuentra disminuido de volumen, presenta algunas bandas parenquimatosas retráctiles y nódulos calcificados. Otros pequeños nódulos calcificados bilaterales, benignos. No se observa focos de condensación. Nódulo pulmonar sólido de 6 mm en el segmento basal anteromedial del lóbulo inferior izquierdo (imagen 320). Acuñamiento del cuerpo vertebral T12 y leve disminución de altura de T8. Pequeña hernia hiatal por deslizamiento. Pequeños nódulos tiroideos hipodensos bilaterales.

IMPRESIÓN:
Ateromatosis aortocoronaria, con placas de aspecto vulnerable en la aorta descendente. Cambios de aspecto secuelar pulmonares en el lóbulo superior derecho. Pequeño nódulo pulmonar del lóbulo inferior izquierdo de naturaleza indeterminada. Pequeña hernia hiatal.